Tomografía computada de tórax

Descripción de hallazgos:
Tráquea y bronquios principales permeables. Evaluación del parénquima pulmonar limitada por adquisiciones en espiración, en estas condiciones se reconoce condensación del lóbulo inferior izquierdo, con broncograma aéreo, asociado a disminución de volumen y condensación atelectásica de los segmentos basales del lóbulo inferior derecho. Derrame pleural laminar. Drenaje pleural bilateral y mediastínico subcifoideo. Cambios de cirugía de revascularización miocárdica y plastía en válvula mitral. Vía venosa izquierda con extremo distal en tronco venoso izquierdo. Calcificación de la aorta ascendente y las arterias coronarias. Las imágenes de abdomen superior muestran leve ascitis y signos de daño hepático. Sonda enteral por esófago torácico, con extremo distal dirigido al abdomen. Suturas de alambre del esternón. No observo colecciones.

Impresión:
Consolidación lóbulo inferior izquierdo, sugerente de neumonia. Ateromatosis aortocoronaria. Signos de daño hepático. Leve ascitis.